INFORME DE TC DE TÓRAX

HALLAZGOS:
Árbol traqueo-bronquial principal permeable. Engrosamiento bronquial difuso, secreciones traqueobronquiales y algunas imágenes de impactación mucosa en bronquios subsegmentarios bilaterales. Parénquima pulmonar sin focos de condensación. Algunas opacidades nodulares centrolobulillares menores de 3 mm y tenues áreas de vidrio esmerilado de predominio en lóbulos superiores. Leve enfisema pulmonar centrolobulillar y paraseptal. No se identifican nódulos pulmonares sólidos de aspecto sospechoso. Corazón de tamaño normal. Calcificaciones en vasos coronarios. Grandes vasos mediastínicos de calibre normal, con calcificaciones parietales en aorta torácica y troncos vasculares supraaórticos. Como variante anatómica la carótida común izquierda nace el tronco arterioso braquiocefálico derecho. Tronco de la arteria pulmonar de 29 mm de diámetro, con relación arteria pulmonar / aorta menor de 1. No se observan linfonodos mediastínicos mayores de 10 mm. No se identifican lesiones óseas traumáticas ni destructivas evidentes en el esqueleto torácico. Disminución difusa de la densidad hepática y algunos granulomas calcificados en lóbulo hepático derecho.

IMPRESIÓN:
Enfisema pulmonar y signos de bronquiolitis respiratoria, posiblemente en contexto de enfermedad relacionada al hábito tabáquico. Ateromatosis aortocoronaria y de vasos supraaórticos. Esteatosis hepática.